Descripción de hallazgos: Árbol tráqueo-bronquial principal permeable. Grandes vasos mediastínicos de trayecto y calibre normal. Catéter venoso central, con su lumen distal en aurícula derecha Pulmones bien insuflados, sin imágenes de condensación. No se observan nódulos pulmonares mayores de 4 mm. No se observa derrame pleural. No se observa linfonodos mediastínicos aumentados de tamaño. Corazón de tamaño normal. Linfonodos axilares levemente aumentados de tamaño.
Impresión: Examen sin hallazgos sugerentes de neumonia.